TOMOGRAFÍA COMPUTADA DE TÓRAX

HALLAZGOS:
Tráquea y bronquios principales permeables. Grandes vasos mediastínicos de trayecto y calibre normal. No se observa imágenes de condensación. Nódulo sólido de 5 mm en el segmento basal lateral del lóbulo inferior izquierdo (imagen 200). No se observa derrame pleural. No se observa linfonodos mediastínicos aumentados de tamaño. Corazón de tamaño normal. No se evidencia derrame pericárdico. Esqueleto torácico sin lesiones infiltrativas ni traumáticas. Pequeña hernia hiatal por deslizamiento.

IMPRESIÓN:
Pequeño nódulo pulmonar del lóbulo inferior izquierdo de naturaleza indeterminada. Pequeña hernia hiatal.